TC de tórax

Descripción de hallazgos:
Pulmones adecuadamente insuflados, sin imágenes de condensación ni nódulos. No se identifica derrame pleural. Traquea y bronquios fuente permeables, de trayecto conservado. No se identifican bronquiectasias. Grandes vasos mediastinicos de trayecto normal Corazón de morfología y tamaño normal. No se observan adenopatías mediastinicas ni hiliares. Estructuras oseas sin alteraciones. Incidentalmente se observa nodulo en el lóbulo tiroideo izquierdo, de 2cm de diámetro, con calcificación puntiforme en su interior. Pequeñas imágenes nodulares hipodensas hepaticas, compatibles con quistes.

Impresión:
Examen sin hallazgos de bronquiectasias. Nódulo tiroideo izquierdo.